TC de tórax

Antecedentes clínicos Apnea del sueño. Tabaco suspendido hace 4 meses. Hallazgos. Vía aérea principal permeable, con leve engrosamiento parietal difuso. Trazas de enfisema pulmonar en lóbulos superiores. Pequeños nódulos sólidos no mayores de 3 mm bilaterales. No se observa nódulos de morfología sospechosa. No se identifica áreas de condensación. Tenue patrón de atenuación en mosaico pulmonar bilateral, con vidrio esmerilado parcheado peribroncovascular, algo mayor en lóbulos superiores, con mínima dilatación bronquiolar. No se observa panal.. Escasas densidades micronodulares centrolobulillares en vidrio esmerilado de lóbulos superiores. No hay evidencias de derrame pleural. Corazón de tamaño normal. Arteria pulmonar de calibre conservado. Aorta de calibre y trayecto normales, con placas de ateroma calcificadas en las paredes. Pequeñas calcificaciones en arterias coronarias. Arteria subclavia derecha aberrante como variante de la normalidad, con pequeñas calcificaciones parietales. No se identifica adenopatías en mediastino. Pequeña hernia del hiato por deslizamiento. Tenues imágenes hipodensas en el esqueleto axial, algunas en el esternón con discreto compromiso de la cortical. Esteatosis hepática difusa. Hernia la pared abdominal anterior supraumbilical en relación a cicatriz de laparotomía de 53 mm.

Impresión diagnóstica:
Patrón en mosaico y vidrio esmerilado pulmonar bilateral, inespecíficos. Dentro de los diagnósticos diferenciales considerar neumonitis por hipersensibilidad subaguda y daño pulmonar relacionado a tabaco. Trazas de enfisema pulmonar. Leve ateromatosis aortocoronaria. Pequeña hernia hiatal. Esteatosis hepática difusa. Pequeñas lesiones óseas hipodensas, inespecíficas.